Informe de TC de tórax
Hallazgos: Tráquea y bronquios principales permeables. Parénquima pulmonar de volumen y arquitectura conservados. No se demostró áreas de condensación. Nódulos adosados en lóbulos inferiores, de morfología triangular, con características de linfonodos (imagen 153, 205, 210, 214). Los nódulos descritos no han variado y no se observan nuevas nódulos. Corazón y grandes vasos mediastino de calibre y trayecto conservado. Moderada calcificación de arterias coronarias y leve calcificación de aorta torácica. No se demostró lesiones óseas de tipo destructivas.
Impresión: Nódulos pulmonares de morfología benigna, compatible con linfonodos intrapulmonares, y sin cambios con respecto estudio previo. Ateromatosis coronaria.